TC de tórax
Hallazgos: Artefacto de movimiento respiratorio, que degrada la calidad de la imagen. Adecuado contraste de arteria pulmonar y ramas principales. No se observan defectos de llene sugerentes de trombos. Tronco de la arteria pulmonar de calibre normal. Corazón globalmente aumentado de tamaño, con una relación VD-VI menor a uno. Aorta torácica de calibre conservado, con algunas placas de ateroma parietales. Linfonodos mediastínicos de tamaño normal. Vía aérea principal permeable. Leve engrosamiento de las paredes bronquiales bilateral, mayor en lóbulos inferiores. Condensación y atelectasia parcial del lóbulo inferior izquierdo. Patrón de atenuación en mosaico pulmonar bilateral, con aparentemente menor número de estructuras vasculares en las zonas de menor densidad. Leve enfisema paraseptal y centrolobulilar bilateral. Derrame pleural moderado a izquierda, con densidad de líquido. Calcificaciones en la pared de la vesícula biliar. Fracturas costales izquierdas de aspecto no reciente.
Impresión diagnóstica: Examen sin evidencias de tromboembolismo pulmonar. Condensación y atelectasia parcial del lóbulo inferior izquierdo. Moderado derrame pleural izquierdo. Ateromatosis cálcica aórtica. Cardiomegalia. Los hallazgos descritos a nivel vesicular pueden corresponder a colelitiasis o a vesícula en porcelana.